TC de tórax
Hallazgos: Árbol tráqueo-bronquial principal permeable. Grandes vasos mediastínicos de trayecto y calibre normal. La aorta ascendente mide 32 mm, la descendente 23 mm y el tronco de la arteria pulmonar mide 26 mm. Pulmones bien insuflados, sin sombras de condensación. El nódulo visualizado en tomografía de septiembre del 2011 no se observa. En esta zona actualmente se define una banda atelectásica Se observa extenso enfisema centrolobulillar. Bandas atelectásicas subsegmentarias bibasales. No se observa derrame pleural. No se observa linfonodos mediastínicos aumentados de tamaño. Corazón de tamaño normal.
Impresión diagnóstica: Enfisema centrolobulillar difuso bilateral. Bandas atelectásicas bilaterales